Hallazgos: Arbol traqueo bronquial principal permeable. Moderado derrame pleural izquierdo de menor cuantía respecto a examen previo en la región media y superior, con un lóculo de mayor tamaño en la región inferior. Tubo de pleurostomía ingresa por el espacio intercostal entre la 7ma y 8 va costillas izquierda en la cisura mayor sin relación directa con el lóculo descrito. Atelectasia y condensación principalmente de lóbulo inferior izquierdo y parcial de lóbulo superior izquierdo que ha disminuido al comparar con examen anterior. Ha aparecido una condensación en el segmento superior del LII espontáneamente densa y con algunas calcificaciones puntiformes. Pulmón derecho adecuadamente insuflado, con una pequeña atelectasia en el segmento superior del lóbulo inferior derecho. Leve derrame pleural derecho. No se observa derrame pericárdico. Cardiomegalia a expensas del ventrículo izquierdo. Tronco de la arteria pulmonar mide 30 mm. Aorta ascendente mide 34 mm y la descendente 26 mm con algunas placas ateromatosas calcificadas en su pared. Catéter venoso central ingresando por vena yugular derecha con extremo en aurícula derecha. LInfonodos mediastínicos levemente aumentados de tamaño, sin cambios. Esqueleto torácico sin lesiones.
Impresión: Moderado derrame pleural izquierdo loculado, con un lóculo de mayor tamaño en la región inferior. Atelectasia y condensación del lóbulo inferior y parcial del superior ipsilateral asociado al derrame. Condensación en el segmento superior del LII que no estaba presente en estudio previo. Leve derrame pleural derecho. Ateromatosis aórtica. Cardiomegalia.